HALLAZGOS: Aorta torácica de calibre y trayecto normales en todos sus segmentos, sin aneurismas ni disección. Ateromatosis aórtica. Grandes vasos mediastínicos de calibre normal. Tronco de la arteria pulmonar de 26 mm de diámetro. Ateromatosis aórtica. Corazón de tamaño normal. Moderado derrame pericárdico. Ateromatosis coronaria. No se observan adenopatías mediastínicas. No se identifica derrame pleural. Vía aérea principal permeable. Pequeño divertículo traqueal posterolateral derecho. No se observa focos de condensación. Atelectasias subsegmentarias bilaterales, predominantemente en las bases. Nódulo sólido de 4 mm (imagen 111) en el segmento apicoposterior del lóbulo superior izquierdo. No se identifican lesiones óseas traumáticas ni aspecto agresivo. Esteatosis hepática.
IMPRESIÓN DIAGNÓSTICA: Sin evidencia de síndrome aórtico agudo. Moderado derrame pericárdico. Atelectasias subsegmentarias bilaterales. Ateromatosis aortocoronaria. Esteatosis hepática.